Tomografía computada de tórax

Descripción de hallazgos:
Vía aérea principal permeable. Vidrio esmerilado parcheado de predominio periférico en todos los lóbulos pulmonares, con predominio bibasal, en los lóbulos inferiores se acompaña de condensaciones subpleurales asociadas a leve incurvación y dilatación bronquial y disminución de volumen. No se observa derrame pleural ni neumotórax. Grandes vasos mediastínicos de calibre conservado. Calcificaciones parietales aórticas y en el origen de troncos supraaórticos. Corazón de tamaño normal, no se observa derrame pericárdico. Pequeña hernia hiatal por deslizamiento. No se identificaron linfonodos mayores de 10 mm. Sin lesiones óseas de carácter agresivo.

Impresión diagnóstica:
Hallazgos altamente sugerentes de neumonía por Covid 19, con algunos elementos de organización en los lóbulos inferiores. Ateromatosis aórtica. Hernia hiatal.